Informe de TC de tórax

Hallazgos:
Examen técnicamente adecuado, con buena opacificación de la arteria pulmonar y sus ramas. No se observan defectos de llene en el árbol arterial pulmonar compatibles con trombos. Tronco de la arteria pulmonar de 26 mm de diámetro. Cámaras cardiacas de tamaño conservado, con relación VD/VI < 1. Grandes vasos mediastínicos sin alteraciones. Ateromatosis aórtica y de troncos supraaórticos. Extensa ateromatosis de las coronarias. No se observan linfonodos mediastínicos aumentados de tamaño. Superficies pleurales y pericardio sin alteraciones. Árbol traqueo-bronquial principal permeable. Leve engrosamiento bronquial difuso. Focos de condensación y vidrio esmerilado de distribución peribroncovascular, parchados, en todos los lóbulos, que compromete del 10% del parénquima pulmonar. Bandas parenquimatosas subpleurales en ambas bases pulmonares. Cambios degenerativos en columna dorsal.

Impresión diagnóstica:
Examen sin evidencias de tromboembolismo pulmonar. Hallazgos compatibles con patrón típico de neumonía por COVID 19. Ateromatosis coronaria y aórtica.